Hallazgos:
Examen técnicamente adecuado, con buena opacificación de la arteria pulmonar y sus ramas. No se observan defectos de llene en el árbol arterial pulmonar compatibles con trombos. Tronco de la arteria pulmonar de 23 mm de diámetro. Relación VD/VI < 1. Ambos valores en rango normal. Grandes vasos mediastínicos sin alteraciones. No se observan linfonodos mediastínicos aumentados de tamaño. Corazón de tamaño normal. Superficies pleurales y pericardio sin alteraciones. Árbol traqueo-bronquial principal permeable. Focos de condensación, con broncograma aereo en segmentos anterior y posterior de LSD, segmento medial de LM, segmento superior del LID, y segmento basal posterior de LII. Nódulo sólido de 16 mm en el segmento ápicoposterior del LSI. Esqueleto torácico sin lesiones.

Impresión:
Examen sin evidencias de tromboembolismo pulmonar. Múltiples focos de condensación pulmonares, compatibles con un proceso infeccioso multifocal en evolución.